Hallazgos:
Árbol tráqueo bronquial principal permeable. No se identifican focos de condensación ni nódulos sospechosos No se identifica derrame pleural. Corazón de tamaño normal. Pericardio sin alteraciones. Grandes vasos mediastínicos de calibre y trayecto conservado. No se observa linfonodos mediastínicos aumentados de tamaño Foco esclerótico de 6 mm en la cabeza humeral izquierda, sugerente de foco de enostosis.

Impresión:
Examen sin evidencias de diseminación intratorácica de primario conocido.